INFORME DE TC DE TÓRAX
DESCRIPCIÓN DE HALLAZGOS: Tráquea y bronquios principales permeables. Estructuras vasculares mediastínicas de trayecto y calibre normales. No se observa linfonodos mediastínicos aumentados de tamaño. Nódulo calcificado de 4 mm de diámetro en el segmento basal medial del LMD (imagen 96), de aspecto benigno. No se observa nódulos pulmonares sospechosos. Corazón de tamaño normal.
IMPRESIÓN: Sin evidencia de diseminación intratorácica de su enfermedad de base.